Informe de TC de tórax

Hallazgos:
Traquea y bronquios principales permeables. Adecuada opacificación de la arteria pulmonar, la que se observa de calibre en límite superior a nivel de su tronco principal (30mm). No se identifica defectos de llene sugerentes de trombos. Pulmones hipoinsuflados. Algunos septos engrosados. Bandas atelectásicas basales derechas. Derrame pleural bilateral, condensación atelectásica parcial del lóbulo inferior izquierdo. Nódulo de 6mm en el lóbulo medio. Corazón de tamaño normal. No hay derrame pericárdico. Relación ventrículo derecho/ventrículo izquierdo mayor a 1 como signos de sobrecarga ventricular derecha. Imágenes hipodensas de hasta 10mm en el hígado.

Impresión diagnóstica:
Examen negativo para tromboembolismo pulmonar hasta nivel segmentario. Derrame pleural bilateral, mayor a izquierda con atelectasia pasiva en este lado. Nódulo pulmonar de naturaleza indeterminada.